Tomografía computada de tórax
Descripción de hallazgos: Árbol traqueo-bronquial principal permeable. No se observa focos de condensación. Opacidades en vidrio esmerilado en ambas bases. Nódulos pulmonares bilaterales, de contornos lobulados, a derecha de hasta 13 mm de diámetro. En el lado izquierdo se observa una masa de 40 mm de diámetro con centro hipodenso que sugiere necrosis. En el pulmón derecho se visualizan numerosos nódulos y opacidades nodulares en la superficie pleural, la mayor de ellas en relación a la cisura mayor en su aspecto medial. Se ha resuelto el derrame pleural en relación al instalación de un catéter de drenaje ubicado la región basal. Además se observan nódulos centrales, en el lóbulo inferior izquierdo en relación a un bronquio imagen que puede corresponder a adenopatías metastásicas y en el lóbulo superior izquierdo un nódulo con componente endobronquial de 20 mm de diámetro. Adenopatía hiliar derecha metastásica de 14 mm en el eje menor. Corazón de tamaño normal. Grandes vasos mediastínicos de calibre y trayecto normales, con placas ateromatosas mixtas en el arco aórtico origen de los vasos supraaórticos. Calcificaciones en arteria coronaria izquierda. No se observan linfonodos mediastínicos aumentados de tamaño. Esqueleto torácico sin lesiones traumáticas ni infiltrativas evidentes. Tubo de drenaje multipropósito en la base pulmonar derecha.
Impresión: Nódulos pulmonares bilaterales y masa pulmonar basal izquierda compatibles con diseminación torácica de primario conocido. Adenopatías hiliares bilaterales. Metástasis pleurales derechas. Resolución del derrame pleural. Ateromatosis aorto-coronaria.